Informe de TC de tórax
Hallazgos: Examen con artefacto de movimiento y tomado en espiración, con buena opacificación de la arteria pulmonar y sus ramas. La arteria pulmonar derecha presenta un gran defecto de llene central que compromete las ramas para el lóbulo superior, medio e inferior con extensión hacia ramas subsegmentarias. A izquierda también se identifica un trombo agudo que se ubica en la bifurcación para los lóbulos superior e inferior, con extensión a ramas subsegmentarias distales. El tronco de la arteria pulmonar mide 36 mm de diámetro. Cámaras cardiaca derecha de leve mayor tamaño, con relación VD/VI > 1. Grandes vasos mediastínicos sin alteraciones evidentes. No se observan linfonodos mediastínicos aumentados de tamaño. Superficies pleurales y pericardio sin alteraciones. Árbol traqueo-bronquial principal permeable. Pequeño foco de condensación periférico en el segmento apical del lóbulo inferior izquierdo, sugerente de infarto pulmonar. No se observa otros focos de condensación. Esqueleto torácico sin lesiones traumáticas ni infiltrativas evidentes.
Impresión: Tromboembolismo pulmonar agudo de ambas arterias pulmonares, con extensión hacia segmentos distales, asociado a signos de sobrecarga ventricular derecha. Pequeño foco de condensación en el lóbulo inferior izquierdo, sugerente de infarto pulmonar.